Descripción de hallazgos:
Tráquea y bronquios principales permeables. Leve dilatación bronquial cilíndrica en los lóbulos inferiores. Enfisema paraseptal sustancial bilateral. Bandas atelectásicas bibasales. Nódulos sólidos de 4 mm del segmento lateral del lóbulo medio y del segmento basal anterior del lóbulo inferior derecho. No se observan focos de condensación ni nódulos de morfología sospechosa. Superficies pleurales sin alteraciones. Corazón de tamaño normal. Pericardio fino. Grandes vasos mediastínicos de trayecto y calibre normal. No se observan linfonodos aumentados de tamaño. Gran hernia hiatal de 91 mm, con ascenso de tejido adiposo, del fondo y cuerpo gástrico a través del hiato esofágico que mide 38 mm. Esqueleto tóracico sin lesiones traumáticas ni destructivas.

Impresión:
Voluminosa hernia hiatal. Enfisema pulmonar.